Informe de TC de tórax
Hallazgos: Vía aérea con algunas secreciones en la tráquea. Traqueostomía permeable, con su extremo distal ubicado a 57 mm de la carina. Persiste condensación y atelectasia del segmento lingular, de mayor cuantía respecto a examen previo. No se observan nódulos pulmonares sospechosos. Ha aumentado el engrosamiento septal y del intersticio axial de los lóbulos superiores. Derrame pleural bilateral moderado a derecha y severo a izquierda, con densidad cercana al agua, de mayor cuantía que en examen previo. Atelectasia subsegmentaria basal derecha. Superficie pericárdica sin alteraciones. Corazón de tamaño normal. Grandes vasos mediastínicos de calibre y trayecto normales. No se observan linfonodos mediastínicos de más de 10 mm de diámetro. Ha disminuido el enfisema de partes blandas cervical inferior y el líquido cervical y mediastínico. No se observa colecciones mediastínicas. Alteración ósea difusa ya descrita, sin cambios.
Impresión: Derrame pleural bilateral de mayor cuantía que en tomografía previa. Condensación y atelectasia de la língula, de mayor tamaño. Signos de edema intersticial de lóbulos superiores, de mayor cuantía.